TC de tórax

Hallazgos:
Árbol tráqueo bronquial principal permeable. No se observa focos de condensación ni nódulos de carácter sospechoso. Superficies pleurales y pericardio sin alteraciones. Corazón de tamaño normal. Grandes vasos mediastínicos de trayecto y calibre normales. Placas calcificadas en el arco aórtico y aorta descendente. No se observa linfonodos mediastínicos aumentados de tamaño. Esqueleto torácico sin lesiones destructivas evidentes. Nefrolitiasis bilateral como hallazgo incidental.

Impresión:
Ateromatosis aórtica. Resto del estudio sin hallazgos patológicos.